Tomografía computada de tórax

Hallazgos:
Aorta torácica de calibre y trayecto conservados en todos sus segmentos, con marcado engrosamiento parietal concéntrico con hiperrealce desde el arco aórtico hasta la porción visible de la aorta abdominal, con lumen de calibre conservado. No se observan flap de disección. No se observa compromiso de los vasos supraaórticos. Tronco de la arteria pulmonar de 29 mm de diámetro. Corazón de tamaño normal. Árbol traqueo-bronquial principal permeable. Opacidades lineales en ambos lóbulos inferiores y en la língula asociada algunos focos de relleno alveolar. Linfonodos mediastínicos de tamaño normal. Pericardio sin alteraciones. Derrame pleural izquierdo, de cuantía. Esqueleto torácico sin lesiones.

Impresión:
Signos de vasculitis de la aorta torácica. Considerar enfermedad de Takayasu como diagnóstico diferencial. Opacidades lineales en ambos lóbulos inferiores y língula asociada algunos focos de relleno alveolar. Considerar proceso inflamatorio infeccioso. Derrame pleural izquierdo.